Tomografía computada de tórax
Descripción de hallazgos: Árbol traqueo bronquial principal permeable. No se observa focos de condensación. Opacidad en banda pleuroparenquimatosa periférica en el lóbulo superior izquierdo, posiblemente cicatricial. Pequeños nódulos pulmonares de 3 mm en los segmentos anterior del lóbulo superior derecho y lateral del lóbulo medio (imágenes 144 y 210, respectivamente). Superficies pleurales y pericardio sin alteraciones. Corazón de tamaño normal. Grandes vasos mediastínicos de trayecto y calibre normales. Várices periesofágicas. No se observan linfonodos mediastínicos ni hiliares aumentados de tamaño. Esqueleto torácico sin lesiones de aspecto infiltrativo ni destructivo evidentes. Ginecomastia bilateral.
Impresión diagnóstica: Pequeños nódulos pulmonares derechos, de naturaleza indeterminada.